Informe de TC de tórax

Hallazgos:
Árbol tráqueo-bronquial principal permeable. No se observa focos de condensación. Nódulos pulmonares bilaterales de hasta 5 mm, sin cambios significativos con respecto a estudio previo. No se identifica nuevos nódulos pulmonares. No se identifica derrame pleural. Pericardio sin alteraciones. Corazón de tamaño conservado. Grandes vasos mediastínicos de calibre y trayecto conservados. No se observa linfonodos mediastínicos mayores a 10 mm. No se observa lesiones óseas destructivas ni traumáticas en el esqueleto óseo torácico. Reservorio de QMT en región pectoral izquierda con extremo distal en tronco venoso braquiocefálico izquierdo. Nódulo tiroideo izquierdo, de 7 mm, sin cambios respecto a estudio previo.

Impresión diagnóstica:
Nódulos pulmonares bilaterales, sin cambios con respecto a estudio previo. Nódulo tiroideo izquierdo sin cambios.